TC de tórax

Antecedentes clínicos:
Shock hemorrágico, trasplante hepático, hepatitis. Última tomografía para comparar de marzo de 2019.

Descripción de hallazgos:
Artefacto por movimiento respiratorio y adquisición en espiración. Vía aérea principal permeable. Tubo traqueal en posición alta. Secreciones en el bronquio fuente izquierdo. Atelectasia parcial de los lóbulos inferiores. Derrame pleural derecho moderado e izquierdo leve, con densidad de agua, no loculado. Grandes vasos mediastínicos permeables. Aumento de calibre del tronco de la arteria pulmonar, mide 32 mm. Corazón de tamaño normal. No se observa derrame pericárdico. Extensas calcificaciones en arterias coronarias. Adenopatías paracardíacas derechas de hasta 11 mm. Sonda enteral avanzada a abdomen. Catéter yugular derecho con extremo distal en vena braquiocefálica derecha. Extremo distal de catéter de inserción periférica izquierdo en vena torácica lateral. Sin lesiones óseas de carácter agresivo.